TC de tórax

Descripción de hallazgos:
Tenue defecto de llene en arteria segmentaria basal posterior derecha. Arteria pulmonar a nivel de la bifurcación de calibre normal, con un diámetro de 22mm. Cámaras cardiacas de tamaño normal, sin desviación de septo y con relación VD/VI menor a 1. Árbol tráqueo-bronquial principal permeable. Grandes vasos mediastínicos de trayecto y calibre normal. Pulmones bien insuflados, sin imágenes de nódulos. Condensación en el segmento basal posterior del lóbulo inferior derecho con leve derrame pleural. No se observa derrame pleural. No se observa linfonodos mediastínicos aumentados de tamaño. Incidentalmente se observa una lesión tiroidea de aspecto quístico 8mm, en el lóbulo tiroideo derecho.

Impresión diagnóstica:
Examen compatible con TEP segmentario basal derecho y posible infarto periférico que puede ser parte de su TEP previo.